Informe de TC de tórax

Descripción de hallazgos:
Tráquea y bronquios principales permeables. Con respecto a tomografía computada previa han disminuido en forma significativa la opacidades en vidrio esmerilado y relleno alveolar bilaterales, persistiendo solo un tenue incremento de la densidad pulmonar en los segmentos previamente comprometidos. Presencia de quistes subpleurales y opacidades reticulares corticales especialmente en lóbulo inferior derecho, probablemente reflejando algún grado de fibrosis. No observo opacidades pulmonares nuevas. En el lóbulo superior derecho persisten nódulo alargado de 5 mm (imagen 30). Corazón, grandes vasos mediastino de calibre y trayecto conservados. No se demostró adenopatías mediastínicas, ganglios hiliares derechos aumentado de tamaño hasta 10 mm. Vía venosa derecha con extremo distal en aurícula derecha. Las imágenes de abdomen superior muestran un aneurisma parcialmente calcificado de arteria esplénica.

Impresión:
Control de vasculitis que respecto tomografía de noviembre de 2015 muestra resolución casi total de la opacidades pulmonares sin nuevas opacidades en este estudio. Escasa fibrosis cortical especialmente en lóbulo inferior derecho.